Tomografía computada de tórax

Hallazgos:
Vía aérea principal permeable. No se observa condensaciones. Varios nódulos pulmonares sólidos bilaterales de distribución aleatoria, de distintos tamaños, de predominio periférico y basal, el mayor en el segmento lateral del lóbulo medio de 17 mm. No se observa derrame pleural. Grandes vasos mediastínicos de calibre normal, algunas calcificaciones parietales en la aorta ascendente y en los velos de la válvula aórtica. Corazón de tamaño normal. Calcificaciones coronarias. Mínima cantidad de líquido pericárdico. Adenopatía paracardíaca derecha de 10 mm. Sin lesiones óseas de carácter agresivo. Múltiples lesiones focales hepáticas descritas en tomografía reciente.

Impresión:
Nódulos pulmonares bilaterales compatibles con implantes secundarios. Adenopatía paracardíaca derecha. Ateromatosis aortocoronaria.